TOMOGRAFÍA COMPUTADA DE TÓRAX
HALLAZGOS: Árbol tráqueo-bronquial principal permeable. Grandes vasos mediastínicos permeables y de calibre normal. Algunas imágenes de enfisema centrolobulillar. No hay derrame pleural ni neumotórax. No se observa adenopatías axilares, hiliares ni mediastínicas. Corazón de tamaño normal, sin derrame pericárdico.
IMPRESIÓN: No hay evidencias de diseminación intratorácica de su enfermedad de base. Enfisema centrolobulillar.